TC de tórax
Hallazgos: Vía aérea central permeable. No se observan focos de condensación ni nódulos sospechosos. Tenue retículo subpleural y bandas atelectásicas en el aspecto posterior de los lóbulos inferiores, que se revierte al adquirir en prono, de aspecto hipoventilatorio. Superficies pleurales sin alteraciones. Corazón de tamaño normal. Grandes vasos mediastínicos de trayecto calibre normales. No se observan adenopatías mediastínicas, hiliares ni axilares. Nódulos tiroideos hipodensos bilaterales de hasta 6 mm. No se observa lesiones óseas de aspecto agresivo.
Impresión diagnóstica: Pequeños nódulos tiroideos